Informe de TC de tórax
Descripción de hallazgos: Adecuado contraste de la arteria pulmonar. No se observa defectos de llene en sus ramas principales. Tronco arterial pulmonar de calibre normal. Corazón de tamaño conservado, no se observa derrame pericárdico. Calcificaciones en arterias coronarias. Aorta torácica permeable de calibre normal, con placas de ateroma calcificadas parietales. Pequeña hernia hiatal por deslizamiento. No se observa adenopatías. No se identifica derrame pleural ni neumotórax. Vía aérea principal permeable. Engrosamiento difuso de las paredes bronquiales. No se identifica focos de condensación. Dos nódulos pulmonares sólidos de 9 mm en el segmento superior del lóbulo inferior derecho y un nódulo de 4 mm en el segmento anterior del lóbulo superior derecho. Esqueleto torácico sin lesiones traumáticas ni destructivas. Bandas atelectásicas bibasales.
Impresión: Sin evidencias de tromboembolismo pulmonar. Ateromatosis aortocoronaria. Nódulos pulmonares derechos de naturaleza indeterminada. Pequeña hernia hiatal.